Tomografía computada de tórax
Antecedentes: Fibrosis pulmonar. Artritis reumatoidea. Pericardio persistente. Bronquiolitis obstructiva.
Descripción de hallazgos: Vía aérea permeable. Bronquiectasia aislada en el lóbulo inferior derecho. No se observan focos de condensación. Persisten los signos de enfermedad pulmonar intersticial fibrosa sin cambios significativos. No se han agregado focos de condensación o nódulos. Leve enfisema pulmonar. Pleura normal. En el territorio vascular pulmonar no se observan defectos de llene que sugieran trombos. El tronco de la arteria pulmonar mide 23 mm. Corazón de tamaño normal, sin signos de sobrecarga derecha. Aorta de trayecto y calibre normal. Placas de ateroma en la pared aórtica y arterias coronarias. Linfonodos hiliares y mediastínicos de tamaño normal. Hernia hiatal por deslizamiento con el fondo gástrico en el tórax. Estructura ósea sin lesiones. Nódulos suprarrenales sin cambios.
Impresión: Examen sin evidencia de tromboembolismo pulmonar con signos de sobrecarga derecha. Enfermedad pulmonar intersticial fibrosa sin cambios significativos. Hernia hiatal. Aterosclerosis aórtica y coronaria.